Tomografía computada de tórax
Hallazgos: Arteria pulmonar adecuadamente contrastada, de calibre normal, a nivel del tronco mide 22 mm. Se observa un defecto de llene hipodenso con dilatación de arteria subsegmentaria basal lateral derecha, compatible con tromboembolismo pulmonar de aspecto agudo. Disminución de calibre abrupto con retardo en la opacificación de la arteria para los segmentos basal posterior y lateral del lóbulo inferior derecho asociado a una imagen de aspecto cicatricial parenquimatosa de base pleural, con leve retracción de la pleura adyacente en la base izquierda, lo que sugiere tromboembolismo pulmonar antiguo. Corazón de tamaño normal, relación VD/VI menor de 1. Aorta permeable de calibre normal. Arterias bronquiales de calibre conservado. No se observan adenopatías mediastínicas. Traquea y bronquios principales permeables. Pulmones bien insuflados. No se observan imágenes en mosaico. No se observa derrame pleural ni neumotórax. Incidentalmente se observa colelitiasis en los cortes abdominales.
Impresión diagnóstica: Tromboembolismo pulmonar agudo subsegmentario basal lateral derecho. Secuela de tromboembolismo antiguo basal posterolateral izquierdo, caracterizado por disminución de calibre de arteria suprasegmentaria y cicatriz parenquimatosa.